Informe de TC de tórax
Descripción de hallazgos: Árbol traqueo-bronquial principal permeable. Pulmones sin imágenes de condensación. Engrosamiento pleuropulmonar apical bilateral de predominio derecha. Atelectasias subsegmentarias basales izquierdas y atelectasia parcial del lóbulo superior derecho. Nódulo sólido pulmonar de 4 mm en el LSD (imagen 47). Otro nódulo basal derecho de similar tamaño en el segmento basal posterior del LID (imagen 244). Algunos nódulos pulmonares bilaterales calcificados, benignos. No se observa derrame pleural ni pericárdico. En la superficie pleural del segmento basal posterior del lóbulo inferior derecho se observa imagen nodular de contornos lobulados de 34 mm, de baja densidad. Defectos de llene centrales de las ramas arteriales pulmonares subsegmentarias basal anterior, lateral y posterior del LID y para el segmento basal anteromedial en el LII. Corazón de tamaño normal, con relación VD/VI conservada. Grandes vasos mediastínicos de trayecto y calibre normales. El tronco de la arteria pulmonar mide 23 mm. Mínima ateromatosis aórtica. Dilatación de arterias bronquiales desde la aorta descendente proximal hasta 4 mm. No se observa linfonodos mediastínicos aumentados de tamaño. Esqueleto torácico sin lesiones traumáticas ni infiltrativas evidentes.
Impresión: Tromboembolismo pulmonar subsegmentario bilateral, sin signos de sobrecarga ventricular. Pequeños nódulos pulmonares derechos, de naturaleza indeterminada. Mínima ateromatosis aórtica. Nódulo pleural basal derecho, de naturaleza indeterminada, pudiera corresponder a implante secundario. Dilatación de arterias bronquiales.